Tomografía computada de tórax
Descripción de hallazgos: Artefacto de movimiento respiratorio que limita parcialmente el examen, en este contexto se obtiene adecuada opacificación de la arteria pulmonar y sus ramas principales no identificando defectos de llene en el árbol arterial sugerentes de trombos. Tronco pulmonar de 30 mm de diámetro. Corazón con leve dilatación de la aurícula izquierda. Relación VD / VI conservada. Calcificaciones coronarias. Pericardio fino. Aorta torácica de calibre normal, con placas de ateroma calcificadas. Origen común de la carótida común izquierda y del tronco braquiocefálico, como variante anatómica. Tráquea y bronquios principales permeables. Leve engrosamiento bronquial difuso. Extensas opacidades en vidrio esmerilado y focos de condensación en todos los lóbulos pulmonares, de predominio periférico y basal, algunos de morfología redondeada. También existen algunos focos peribroncovasculares en regiones medias y en lóbulos inferiores. No se aprecia dilatación bronquial significativa. No se observa derrame pleural. Adenopatías paratraqueales derechas, subcarinales e hiliares bilaterales de hasta 13 mm. Esqueleto torácico sin lesiones traumáticas ni destructivas. Calcificaciones mamarias bilaterales.
Impresión: Sin evidencia de tromboembolismo pulmonar. Neumonía multifocal con patrón sugerente de COVID-19. Ateromatosis aortocoronaria. Cardiomegalia.